INFORME DE TC DE TÓRAX

HALLAZGOS:
Adecuado contraste de la arteria pulmonar y sus ramas, no se observaron defectos de llenado que sugieran trombos. Tronco de la arteria pulmonar dilatado, mide 32 mm. Corazón de tamaño normal, no se observa derrame pericárdico. Aorta permeable y de calibre normal. No ha aparecido neumotórax ni derrame pleural. Linfonodos hiliares y mediastínicos sin cambios. Vía aérea principal permeable. Ha disminuido levemente la extensión del compromiso pulmonar bilateral, este corresponde a vidrio esmerilado y a bandas parenquimatosas bilaterales periféricas paralelas a la pleura, sin condensaciones. Leve engrosamiento mucoso en el seno maxilar izquierdo, de aspecto inflamatorio. Nódulo hipodenso cortical renal izquierdo que puede corresponder a quiste. Resto del examen sin nuevos hallazgos relevantes que consignar.

IMPRESIÓN:
Sin evidencias de tromboembolismo pulmonar. Leve disminución del compromiso pulmonar bilateral. Dilatación de la arteria pulmonar.